TC de tórax

Hallazgos:
Árbol traqueo bronquial principal permeable. Pulmones bien insuflados. No se observan focos de condensación. Nódulos pulmonares, cuatro a derecha y tres a izquierda, los dos de mayor tamaño ubicados en el lóbulo inferior derecho de 3 mm (imagen 95), y en lóbulo superior derecho (imagen 34) de 3 mm. Tronco de la arteria pulmonar de calibre normal. No se observan defectos de llene en sus ramas principales. Dilatación leve de la aurícula izquierda, mide hasta 28 cm2 . Aorta de calibre conservado, presenta elongación de su trayecto y de los troncos supraaórticos. Placas calcificadas aórticas y de troncos supra aórticos. En la aurícula derecha se observa un defecto de llene de aproximadamente 35 x 32 mm, el cual presenta aspecto lobulado con realce heterogéneo y que impresiona tener un origen tumoral renal izquierdo, que se extiende desde el abdomen a través de la vena cava inferior, hasta llegar a la aurícula derecha. No se observan linfonodos mediastínicos aumentados de tamaño. Múltiple compromiso óseo de los cuerpos vertebrales, con fracturas por aplastamiento, de las vértebras T1, T3, T5, T7, T12 y L2. Cambios degenerativos de articulaciones glenohumerales.

Impresión diagnóstica:
Los hallazgos descritos en relación al vena cava inferior y la aurícula derecha, impresionan corresponder a extensión de trombo tumoral. Múltiples fracturas de los cuerpos vertebrales. Pequeños nódulos pulmonares inespecíficos.. Leve dilatación de la aurícula izquierda. Fracturas por aplastamiento de cuerpos vertebrales.